TC de tórax
Hallazgos: Árbol traqueo-bronquial principal permeable. Persiste el conglomerado adenopático - lesión masiforme hiliar izquierda de contornos mal definidos, que muestra similar tamaño y extensión respecto a estudio previo, midiendo hasta 34 x 19 mm en sus ejes transverso principales. Esta lesión contacta la rama izquierda de la arteria pulmonar y engloba algunas de sus ramas para el lóbulo superior, comprime la vena superior izquierda y margina estructuras bronquiales del lóbulo superior izquierdo. Asocia la presencia de múltiples adenopatías que permanecen sin cambios, observando en este control algunas con centro hipodenso, siendo las mayores hiliares izquierdas, subcarinales e hiliares derechas de hasta 24 mm, paratraqueales superiores e inferiores bilaterales de 17 mm. También se aprecian algunas cervicales bajas derechas de hasta 15 mm. El nódulo solido irregular de la región apical del lóbulo superior izquierdo de 12 mm, permanece sin variación. Corazón de tamaño normal. Tronco de la arteria pulmonar dilatada, mide 34 mm. Mínimo derrame pericárdico sin cambios. No se observa derrame pleural. Pequeños engrosamientos pleurales nodulares a derecha e izquierda de hasta 11 mm, que muestran calcificación. Resolución casi completa de las opacidades en vidrio esmerilado del lóbulo superior izquierdo y língula, así como las basales izquierdas. Persisten las numerosas pequeñas opacidades nodulares, algunas pericisurales, con mayor compromiso en el campo pulmonar izquierdo, particularmente en língula. Resto del examen sin cambios significativos.
Impresión diagnóstica: Imagen masiforme - conglomerado adenopático hiliar izquierdo, sin cambios significativos. Persisten las múltiples adenopatías mediastínicas e hiliares bilaterales y cervicales inferiores derechas, de naturaleza indeterminada. Resolución significativa de las opacidades en vidrio esmerilado pulmonares. Múltiples pequeños nódulos pulmonares, algunos pericisurales, que predominan en el campo pulmonar izquierdo. Nódulo sólido irregular apical izquierdo persistente. Mínimo derrame pericárdico Dilatación del tronco de la arteria pulmonar.